TC de tórax

Hallazgos:
Árbol traqueo-bronquial principal permeable. Pulmones adecuadamente insuflados, sin imágenes de condensación ni nódulos mayores a 2 mm. Pequeñas bandas atelectásicas bilaterales mayor a derecha. Superficies pleurales y pericardio sin alteraciones. Corazón de tamaño normal. Grandes vasos mediastínicos de trayecto y calibre normales. No se observan linfonodos mediastínicos aumentados de tamaño. Pequeña hernia diafragmática posterior derecha de contenido adiposo. Esqueleto torácico con múltiples lesiones líticas.

Impresión:
Pequeñas bandas atelectásicas bilaterales mayor a derecha. Múltiples lesiones .